TOMOGRAFÍA COMPUTADA DE TÓRAX
HALLAZGOS: Tráquea y grandes bronquios permeables. Cambios postquirúrgicos en campo derecho. Moderado enfisema pulmonar. Nódulo en vidrio esmerilado del lóbulo superior derecho de 5 mm (imagen 112) que no ha variado. Las superficies pleurales, y el pericardio no muestran hallazgos significativos. No se demostró adenopatías mediastínicas. Tiroides aumentada de tamaño, en forma global, nodular, sin cambios significativos. No se demostró lesiones óseas sospechosas.
IMPRESIÓN DIAGNÓSTICA: No se demostró evidencias de recidiva o diseminación torácica. Nódulo pulmonar en vidrio esmerilado, estable. Bocio nodular.